Tomografía computada de tórax

Hallazgos:
Arbol traqueobronquial principal permeable. Fenómeno atelectásico en la base pulmonar izquierda. No observo nódulos ni masas pulmonares. Disminución de volumen de segmentos mediales del lóbulo superior derecho. Aorta y arteria pulmonar de calibre normal. Persiste importante ascenso de la cúpula diafragmática izquierda. No observo derrame pleural izquierdo. No observo adenopatías mediastínicas. Cerclaje de alambre esternal.

Impresión:
Los hallazgos descritos a nivel del hemitórax inferior izquierdo, en relación a la cúpula diafragmática, impresionan estar dentro del contexto de parálisis diafragmática.